TC DE TÓRAX
HALLAZGOS: Se cuenta con tomografía del 18 de marzo de 2013 para comparar. Árbol traqueo-bronquial principal permeable. Opacidades en vidrio esmerilado peribronquiales en segmentos apical y anterior del LSD, ausentes en estudio previo. Persisten aquéllas visualizadas en el segmento anterior del LSI.. Ha aumentado la cantidad de derrame pleural, principalmente a derecha, con atelectasia pasiva de segmentos pulmonares posteriores en forma secundaria. Nódulos pulmonares bilaterales, sin cambios respecto examen previo. Corazón de tamaño normal. Leve cantidad de líquido pericárdico. Grandes vasos mediastínicos de trayecto y calibre normales. Leve ateromatosis cálcica aórtica Linfonodos mediastínicos de tamaño conservado. Esqueleto torácico con alteración difusa concordante con el diagnóstico de referencia..
IMPRESIÓN: Derrame pleural bilateral, mayor que en examen previo. Opacidades en vidrio esmerilado en ambos lóbulos superiores, ausentes en estudio previo, probablemente de origen infeccioso. Resto del examen sin cambios significativos respecto a control previo.